TC de tórax
Hallazgos: Vía aérea principal permeable. No se observa focos de condensación. Pequeño nódulo de 2 mm en segmento anterior del lóbulo superior derecho (imagen 137), sin cambios. No se identifica nódulos mayores de 4 mm. Bandas atelectásicas del lóbulo inferior izquierdo. Muy fino retículo periférico basal derecho, inespecífico. Superficies pleurales y pericardio sin alteraciones. Corazón de tamaño normal. Grandes vasos mediastínicos de calibre y trayecto normales. Colaterales venosas en pared torácica izquierda. Linfonodos paraesofágico izquierdo de 10 mm, sin cambios. Algunos linfonodos paracardíacos derechos de hasta 6 mm, de leve mayor tamaño (previo 4 mm). Reservorio de quimioterapia en región pectoral izquierda, con catéter con extremo distal en vena subclavia izquierda. Esqueleto torácico sin lesiones infiltrativas.
Impresión diagnóstica: Control de Ca de colon, sin cambios significativos respecto a último control de noviembre de 2016.